Tomografía computada de tórax
Hallazgos: Tráquea y bronquios principales permeables. Persiste la opacidad de base pleural del segmento basal posterior del LII, de aproximadamente 15 mm. Se ha hecho evidente una pequeña calcificación de 2 mm en su espesor y ha disminuido discretamente su tamaño en el diámetro transversal. No se observa imágenes de condensación ni nódulos sospechosos. Superficies pleurales y pericardio normales. No se observa derrame pleural. Aorta y arteria pulmonar de calibre normal. Corazón de tamaño normal. No se aprecia adenopatías mediastínicas. Esqueleto torácico sin lesiones infiltrativas. Cálculo renal izquierdo, no obstructivo. Hemangioma hepático derecho.
Impresión: Opacidad irregular del LII, de aspecto residual.